TOMOGRAFÍA COMPUTADA DE TÓRAX
DESCRIPCIÓN DE HALLAZGOS: Árbol traqueo- bronquial principal permeable. Nódulo de 5 mm en segmento apical del lóbulo inferior derecho (imagen 231). No se observa imágenes de condensación. Atelectasias subsegmentarias en el lóbulo inferior izquierdo. Derrame pleural izquierdo, laminar. Corazón de tamaño normal. Grandes vasos mediastínicos de trayecto y calibre normales. Ateromatosis cálcica del arco aórtico y aorta descendente. No se observan adenopatías mediastínicas. Linfonodo paracardíaco derecho de 11 mm. Esqueleto torácico sin lesiones traumáticas ni destructivas.
IMPRESIÓN: Nódulo pulmonar derecho de naturaleza indeterminada. Derrame pleural izquierdo, laminar. Adenopatía paracardíaca derecha. Ateromatosis cálcica de la aorta.